Informe de TC de tórax
Descripción de hallazgos: Árbol traqueo-bronquial principal permeable. Tenues densidades centrolobulillares en ambos lobulos superiores. Imagen aislada de enfisema centrolobulillar en el LID. Escasos tapones mucosos en bronquios subsegmentarios. Nódulos poligonales de 6 mm en el LID con aspecto de linfonodos intrapulmonares (imagen 236 y 305). Superficies pleurales y pericardio sin alteraciones. Corazón de tamaño normal. Grandes vasos mediastínicos de trayecto y calibre normales. Ateromatosis aórtica . No se observan linfonodos mediastínicos aumentados de tamaño. Esqueleto torácico sin lesiones traumáticas ni infiltrativas evidentes. Espondilosis multisegmentaria dorsal.
Impresión: Enfisema pulmonar leve. Densidades centrolobulillares que posiblemente traducen bronquiolitis respiratoria asociada a hábito tabáquico. Pequeños nódulos pulmonares con aspecto de linfonodos. Ateromatosis aórtica.